TC de tórax
Antecedentes clínicos: Insuficiencia aórtica severa.
Hallazgos: Tráquea y bronquios permeables. No se observan focos de condensación o nódulos mayores de 3 mm. No se observa derrame pleural. Arteria pulmonar levemente dilatada, mide 31 mm. Aorta torácica trayecto normal. Placas de ateroma en la pared aórtica del cayado y aorta descendente. La aorta ascendente levemente dilatada, mide 40 mm. El cayado mide 31 mm y la aorta descendente 34 mm. Calcificaciones en arterias coronarias. Corazón con prominencia del ventrículo izquierdo. Pericardio de grosor normal. No se observan adenopatías hiliares o mediastínicas. Estructura ósea sin lesiones destructivas o infiltrativas.
Impresión: Leve dilatación de la aorta ascendente y de la arteria pulmonar. Aterosclerosis aórtica y coronaria.